Informe de TC de tórax

Antecedentes clínicos:
Nódulos pulmonares, enfisema, control. Se cuenta con exámenes previos, último de agosto de 2017.

Hallazgos:
Vía aérea principal permeable. Leve engrosamiento difuso de las paredes bronquiales. Algunas dilataciones bronquiolares cilíndricas en el lóbulo superior derecho, língula y lóbulos inferiores. No se observa focos de condensación. Tenues densidades micronodulares mal definidas periféricas de predominio superior, posiblemente bronquiolitis respiratoria en relación con hábito tabáquico. Nódulo pulmonar sólido bien delimitado de 11 mm central en el segmento basal lateral del lóbulo inferior izquierdo (imagen 226), con finas calcificaciones periféricas, que no ha variado en morfología ni tamaño. Otros pequeños nódulos bilaterales, no mayores de 6 mm, también sin cambios. Leve enfisema pulmonar paraseptal. No se observa derrame pleural. Superficie pleural lisa. Grandes vasos mediastínicos uno de calibre conservado. Placas de ateroma calcificadas parietales aórticas. Corazón de tamaño normal. Calcificaciones coronarias. No se observa adenopatías. Esqueleto torácico sin lesiones destructivas. Disminución difusa de la densidad hepática.

Impresión:
Nódulos pulmonares bilaterales estables. Leve enfisema pulmonar. Ateromatosis aortocoronaria. Algunas bronquiectasias bilaterales. Esteatosis hepática difusa.